Antecedentes:
Sospecha de esta. Taquicardia disnea en su mitad. Antecedente insuficiencia cardíaca descompensada. De EPOC. Placas.

Descripción de hallazgos:
Examen técnicamente adecuado, buena opacificación del tronco arteria pulmonar y sus ramas. No se observan defectos de lleno sugerentes de trombos. El tronco arteria pulmonar aumentado de tamaño, mide 34 mm. Restantes grandes vasos mediastínicos de trayecto calibre normales. Cardiomegalia de predominio de cavidades izquierdas. Ateromatosis aortocoronaria. Marcapasos en el espesor del tejido celular subcutáneo pectoral izquierdo con extremos distales en aurícula y ventrículo derechos. No se observa derrame pericárdico ni pleural. No se observan adenopatías mediastínicas, hiliares ni axilares. Vía aérea central permeable. Moderado enfisema centroacinar y leve paraseptal. Foco de condensación de los segmentos basales del lóbulo inferior derecho. Atelectasia subsegmentaria basal izquierda. No se observan nódulos sospechosos en parénquima evaluable. Tiroides aumentada de tamaño, de aspecto globuloso. No se observa lesiones óseas traumáticas ni destructivas.

Impresión diagnóstica:
Examen negativo para tromboembolismo pulmonar. Neumonía del lóbulo inferior derecho. Moderado enfisema pulmonar. Aumento de calibre del tronco arteria pulmonar que puede traducir signos de hipertensión pulmonar. Cardiomegalia de predominio izquierdo. Ateromatosis aortocoronaria. Bocio tiroideo.